TC de tórax

Descripción de hallazgos:
Se logra adecuado contraste a nivel de arteria pulmonar y ramas segmentarias. Escaso reflujo de contraste hacia vena cava inferior. No se observan defectos de llenado sugerentes de trombos hasta ramas segmentarias. Arteria pulmonar a nivel de la bifurcación de calibre aumentado hasta 33 mm. En fase angiografica de aorta, no se observan flaps de disección ni salientes de perfil. Aorta ascendente mide 36 mm y descendente mide 24 mm, con marcada irregularidad de su lumen y calcificación severa en cayado, aota descendente y ramas supraaorticas. No se observan imagen compatible con hematoma intramural. Cámaras ventriculares aumentadas de tamaño, con relación VD/VI menor a 1. Crecimiento biauricular con predominio de aurícula izquierda. Árbol tráqueo-bronquial principal permeable, el lumen del bronquio para el lóbulo inferior izquierdo se encuentra ocupado con secreciones. Pulmones bien insuflados. Se observa un patrón de atenuación en mosaico a ambos lados, sin imágenes de condensación. Engrosamiento del intersticio periférico de predomio bibasal. Atelectasia subsegmentaria basal izquierda. Escasas bronquiolectasias. Se mantiene sin variaciones nódulo de aspecto cicatricial en el vértice del LSI . Mínimo derrame pleural a derecha. No se observa linfonodos mediastínicos aumentados de tamaño. Esófago con sonda enteral avanzada hacia abdomen.

Impresión:
Sin evidencias de tromboembolismo. Signos de hipertensión pulmonar. Patrón de atenuación pulmonar en mosaico y marcada alteración de vía aérea, sugerentes de bronquiolitis obliterativa. Ateromatosis calcica aórtica (aorta en porcelana) y coronaria. Cardiomegalia a expensas de ambas aurículas, edema pulmonar insterticial.